Hallazgos: Árbol tráqueo-bronquial principal permeable. No se observa imágenes de condensación. Fenómenos atelectásicos en los lóbulos inferiores. No se observa derrame pleural. Grandes vasos mediastínicos de trayecto y calibre normales. Corazón de tamaño normal. No se observa linfonodos mediastínicos aumentados de tamaño. Aumento de tamaño difuso de la glándula tiroides.
Impresión: Bocio difuso.